Descripción de hallazgos:
Árbol tráqueo-bronquial principal permeable. Grandes vasos mediastínicos de trayecto y calibre normal. Aorta ascendente mide 28 mm, descendente 22 mm, y arteria pulmonar 22 mm. Pulmones bien insuflados. Múltiples nódulos de distribución al azar en todos los lóbulos pulmonares, correspondientes a diseminación hematógena que miden entre 2 y 8 mm. Masa de 46 x 34 x mm en lóbulo superior izquierdo que ocupa bronquio adyacente y contacta ampliamente la pared torácica. Esta masa realza con el medio de contraste en forma heterogénea. Se rodea de un halo en vidrio esmerilado. Existe una ocupación del espacio aéreo central de 28 x 29 mm, en el lóbulo inferior izquierdo, heterogénea asociado a engrosamiento septal y bronquial que sugiere una invasión linfática. No se observa derrame pleural. Adenopatias paratraqueales superiores e inferiores, subcarinales y prevasculares la mayor de 19 mm, con centro hipodenso y periferia captante. Adenopatías hiliares izquierdas de 19 mm. Corazón de tamaño normal. Leve derrame pericárdico. Lesión esclerótica en el manubrio esternal.

Impresión diagnóstica:
Masa en el lóbulo superior izquierdo de aspecto neoplásico. Condensación de aspecto neoplásico en el lóbulo inferior izquierdo con signos de compromiso linfático secundario. Numerosas metástasis pulmonares. Adenopatías mediastinicas, subcarinales, prevasculares e hiliares izquierdas. Lesión ósea esclerótica esternal. Leve derrame pericárdico.